TOMOGRAFÍA COMPUTADA DE TÓRAX

DESCRIPCIÓN DE HALLAZGOS:
Tráquea y bronquios principales permeables. Pulmones marcadamente hipoinsuflados, con algunas opacidades en vidrio esmerilado y atelectasias subsegmentarias principalmente en língula y lóbulo inferior izquierdo. No se identifican imágenes de condensación ni nódulos sospechosos. Superficies pleurales y pericardio sin alteraciones. Corazón de tamaño normal. Ateromatosis coronaria. Marcapaso en tejido celular subcutáneo infraclavicular izquierdo, con electrodos cuyos extremos distales se ubican en aurícula y ventrículo derechos. Dilatación del tronco de la arteria pulmonar, mide 31 mm. Aorta y troncos supraaórticos de calibre normal, con placas ateromatosas mixtas en la aorta torácica. No se observan linfonodos mediastínicos mayores a 10 mm. Linfonodo subcarinal calcificado. Esqueleto torácico sin evidencias de lesiones traumáticas ni destructivas.

IMPRESIÓN:
Dilatación del tronco de la arteria pulmonar que puede estar en contexto de una hipertensión pulmonar. Ateromatosis aórtica y coronaria.